Antecedentes clínicos: Neoplasia de colon.
Descripción de hallazgos: Tráquea y bronquios permeables. No se observan focos de condensación ni nódulos sospechosos. Superficies pleurales normales. Aorta torácica y arteria pulmonar de calibre conservado. Placas de ateroma en la pared aórtica. Corazón de tamaño normal. Electrodos de estimulación eléctrica con extremo en aurícula y VD. Linfonodos mediastínicos e hiliares de tamaño normal. Estructura ósea sin lesiones.
Impresión: Examen sin hallazgos sugerentes de diseminación en el tórax.